Descripción de hallazgos: Tráquea y bronquios principales permeables. Extensas condensaciones masiformes que comprometen todo el lóbulo inferior derecho y la periferia del lóbulo medio, presentan áreas hipodensas e imágenes aéreas en su espesor y determinan amputación bronquial y vascular. También hay amputación de la vena pulmonar inferior derecha y la rama de arteria pulmonar para el lóbulo inferior derecho es pequeña y presenta contenido hipodenso. Múltiples nódulos pulmonares sólidos mal definidos, de distinto tamaño, con distribución aleatoria y predominio en la periferia pulmonar, que comprometen todos los segmentos pulmonares, algunos de ellos cavitados. Los de mayor tamaño de ubicación subpleural, miden hasta 17 mm. Tronco de la arteria pulmonar mide 28 mm. Calcificaciones parietales en aorta y coronarias. Leve derrame pleural derecho. Adenopatías mediastínicas en grupos ganglionares paratraqueal inferior derecho, subcarinales e hiliares derechas de hasta 15 mm. Linfonodos hiliares izquierdos de hasta 8 mm. Corazón de tamaño normal. No se identifica derrame pericárdico. Arco costal posterior de 6ta costilla derecha con destrucción ni compromiso de tipo mixto, asociado a reacción perióstica de tipo agresivo y leve componente de partes blandas. Lesión esclerótica en cuerpo vertebral de T12, inespecífica. Pequeños nódulos tiroideos bilaterales. Dilatación de la vía biliar extrahepática hasta 11 mm en el colédoco.
Impresión: Condensaciones masiformes pulmonares derechas y nódulos pulmonares bilaterales de aspecto neoplásico, según lo descrito con lesión dominante en el lóbulo inferior derecho. Adenopatías mediastínicas e hiliares derechas. Signos de tromboembolismo pulmonar lobar inferior derecho. Derrame pleural derecho de leve cuantía. Osteólisis del sexto arco costal derecho, compatible con implante secundario. Ateromatosis aortocoronaria.